TC de tórax

Hallazgos:
Árbol traqueo-bronquial principal permeable. Pulmones regularmente insuflados. Nódulo subpleural en el segmento superior del lóbulo inferior derecho, de 6 mm (imagen 56), probablemente corresponda a un linfonodo, sin cambios significativos respecto al estudio previo. No se identifican otros nódulos mayores a 5 mm ni focos de condensación. Superficies pleurales sin alteraciones. Corazón de tamaño normal. Pericardio sin alteraciones. Grandes vasos mediastínicos de trayecto y calibre normales. No se identifican linfonodos mediastínicos aumentados de tamaño. Esqueleto torácico sin alteraciones.

Impresión:
Nódulo de aspecto benigno del LID, estable.